INFORME DE TC DE TÓRAX
HALLAZGOS: Árbol traqueobronquial principal permeable. Signos de enfermedad pulmonar intersticial caracterizado por áreas de engrosamiento septal inter e intralobulillar asociado a bronquiectasias y bronquiolectasias por tracción de distribución subpleural en segmentos anteriores de lóbulos superiores, língula y lóbulos inferiores, sin progresión significativa respecto a estudio del 2014. No se observa imágenes de condensación ni nódulos sospechosos. Atelectasias subsegmentarias bibasales. Superficies pleurales y pericardio sin alteraciones. Corazón de tamaño normal. Calcificación en territorio coronario. Grandes vasos mediastínicos de trayecto y calibre normales. Linfonodos mediastínicos paratraqueales izquierdos de hasta 10 mm, sin cambios. Esqueleto torácico sin lesiones traumáticas ni infiltrativas. Artrodesis con barras de fijación posterior y tubos de drenaje en columna lumbar. Enfisema de partes blandas en región lumbar. Dilatación difusa del esófago torácico, con contenido hidroaéreo. Calcificaciones renales bilaterales, ya descritas en estudio previo.
IMPRESIÓN: Enfermedad pulmonar intersticial asociado a dilatación esofágica, en contexto de enfermedad de base, estable respecto a estudio del 2014. Atelectasias subsegmentarias basales y cambios postquirúrgicos recientes en la región lumbar.